Tomografía computada de tórax
Descripción de hallazgos: Examen técnicamente adecuado, con buena opacificación de la arteria pulmonar y sus ramas. Imágenes hipodensas en el lumen de las ramas de la arteria pulmonar lobar inferior derecha que se extiende para los segmentos apical, lateral y posterior del lóbulo inferior ipsilateral, compatibles con trombo agudo. También se identifica un trombo para la rama del segmento basal lateral del lóbulo inferior izquierdo, que se extiende a ramas subsegmentarias. Tronco de la arteria pulmonar de 27 mm de diámetro. Cámaras cardiacas de tamaño conservado, con relación VD/VI < 1. Grandes vasos mediastínicos el derecho normal. Calcificación parietales del arco aórtico. No se observan linfonodos mediastínicos mayores a 10 mm. Calcificación de la pleura parietal basal posterior derecha de 4 mm. No se observa neumotórax, derrame pleural ni pericárdico. Árbol traqueo-bronquial principal permeable. Opacidades reticulares irregulares subpleurales bilaterales, de predominio basales. Bronquiectasias por tracción bibasales, sin evidencias de panalización. No se observan imágenes de condensación ni nódulos sospechosos mayores a 5 mm. Incidentalmente se identifica una lesión quística renal izquierda de 35 mm. También se observa excreción de material de contraste en las cálices renales bilaterales.
Impresión: Tromboembolismo pulmonar bilatera multisegmentario, sin signos de sobrecarga ventricular derecha. Signos de enfermedad pulmonar intersticial. Pequeña calcificación en la pleura parietal basal derecha. Ateromatosis cálcica del arco aórtico. Quiste renal izquierdo.